TOMOGRAFÍA COMPUTADA DE TÓRAX

HALLAZGOS:
Árbol tráqueo bronquial principal permeable. Paredes bronquiales de grosor normal. Escasas densidades centrolobulillares en los lóbulos superiores. No se observa alteración del patrón de atenuacion pulmonar. Densidades reticulares perifericas en el lobulo inferior derecho por fibrosis periosteofitos. En el segmento basal lateral del lóbulo inferior izquierdo se observa un nódulo subpleural de 5 mm. poligonal con aspecto de linfonodo intrapulmonar (imagen 95) y otro nódulo solido de 3 mm. (imagen 80) inespecífico. Superficies pleurales y pericardio sin alteraciones. Corazón de tamaño normal. Grandes vasos mediastínicos de trayecto y calibre conservado. Calcificaciones parietales aortica. No se observan linfonodos hiliares ni mediastínicos mayores a 10 mm. Tiroides de configuración habitual. Esqueleto torácico sin lesiones destructivas. Disminución difusa de los coeficientes de atenuación del hígado, compatible con esteatosis

IMPRESIÓN:
Escasas densidades centrolobulillares en lóbulos superiores que pueden traducir bronquiolitis respiratoria asociada a tabaco. No se observa signos sugerentes de enfermedad difusa de la vía aérea. Ateromatosis aortica. Esteatosis hepática.